TC de tórax
Descripción de hallazgos: Arbol tráqueo bronquial principal permeable. Pulmones adecuadamente insuflados, sin imágenes de condensación. En el lóbulo medio hay dos nodulillos de 3 mm cada uno (img 93 y 96). En LSD nodulo de 4 mm (img 51). Pequeños nodulos calcificados bilaterales. Corazón de tamaño normal. Grandes vasos mediastínicos de trayecto y calibre normal. El tronco de la arteria pulmonar mide 21 mm. Aorta y tronco braquio cefálico con placas ateromatosas calcificadas marginales. No se observa linfonodos mediastínicos aumentados de tamaño. Esqueleto torácico sin lesiones destructivas.
Impresión diagnóstica: Nódulos pulmonares de aspecto indeterminado. Ateromatosis aórtica.